Tomografía computada de tórax

Hallazgos:
Artefacto de movimiento respiratorio Se logra buena opacificación de arteria pulmonar y sus ramas. No se observan defectos de llene en el árbol arterial pulmonar compatibles con trombos. El tronco de la arteria pulmonar mide 28 mm. Cámaras cardíacas de tamaño conservado, con relación VD/VI menor a 1. Grandes vasos mediastínicos de calibre conservado. No se observan linfonodos mediastínicos aumentado de tamaño. No se identifica derrame pleural. Pericardio sin alteraciones. Árbol tráqueo bronquial principal permeable. No se observan focos de condensación. Atelectasia cicatricial en el lóbulo superior izquierdo asociado a bronquiectasias cilíndricas varicosas y una quística de mayor tamaño, sin cambios significativos con respecto a estudio previo. Cambios cicatriciales y atelectasia del segmento superior del lóbulo inferior izquierdo, también sin cambios. Bronquiectasias cilíndricas en segmentos basales del lóbulo inferior izquierdo asociado a leve engrosamiento bronquiolar, algunas con impactación mucosa y pequeños nódulos centrolobulillares, sin variación significativa. Granulomas calcificados, sin cambios. Hernia hiatal por deslizamiento. Acentuada cifosis dorsal. Esqueleto torácico sin evidencia de lesión traumática ni infiltrativa.

Impresión diagnóstica:
Examen sin evidencias de tromboembolismo pulmonar. Atelectasia cicatricial del lóbulo superior izquierdo y del segmento superior del lóbulo inferior izquierdo, sin cambios respecto a examen previo. Hernia hiatal por deslizamiento.